TC DE TÓRAX

HALLAZGOS:
Vía aérea central permeable. Leve enfisema paraseptal en lóbulos superiores. Dos nódulos sólidos menores de 3 mm ubicados en el segmento basal anteromedial del lóbulo inferior izquierdo (imagen 191 y 230, respectivamente), sin variaciones significativas de tamaño. No se reconoce nuevos nódulos sospechosos. No se observa focos de condensación ni derrame pleural. Grandes vasos mediastínicos de calibre y trayecto conservados. Corazón de tamaño normal. No se reconoce derrame pericárdico. No se identifica adenopatías mediastínicas. Esqueleto sin lesiones infiltrativas.

IMPRESIÓN:
Pequeños nódulos pulmonares izquierdos, sin cambios. Leve enfisema pulmonar.